TC de tórax

Hallazgos:
Examen técnicamente adecuado, con buena opacificación de la arteria pulmonar y sus ramas. Se observan defectos de llene parcial en la arteria pulmonar derecha, que se extiende hacia las ramas segmentarias del lóbulo inferior y a la arteria el segmento apical del lóbulo superior compatibles con trombos. Tronco de la arteria pulmonar de diámetro normal mide 26 mm de diámetro. Cámaras cardiacas de tamaño conservado, con relación VD/VI < 1. No se observan linfonodos mediastínicos aumentados de tamaño. Superficies pleurales y pericardio sin alteraciones. Árbol traqueo-bronquial principal permeable. Pulmones sin imágenes de condensación ni nódulos. Esqueleto torácico sin lesiones traumáticas ni infiltrativas evidentes.

Impresión diagnóstica:
Tromboembolismo pulmonar agudo de la arteria lobar derecha con extensión a las arterias segmentarias del lóbulo inferior y a la arteria del segmento apical del superior, sin signos de sobrecarga del ventrículo derecho